TC DE TÓRAX

DESCRIPCIÓN DE HALLAZGOS:
Árbol tráqueo-bronquial principal permeable. Grandes vasos mediastínicos de trayecto y calibre normal. Placas pleurales calcificadas bilaterales en segmentos anteriores de ambos lóbulos superiores. Nódulo pulmonar de 3 mm en el segmento apical del lóbulo superior derecho, sin cambios. No han aparecido nuevos nódulos. Bandas atelectásicas bibasales. No se observa derrame pleural. No se observa linfonodos mediastínicos aumentados de tamaño. Linfonodos paracardiacos derecho de hasta 7 mm. Corazón de tamaño normal. Ateromatosis aórtica. Hernia hiatal por deslizamiento. Reservorio de quimioterapia derecho con catéter ingresado por vía subclavia derecha, con extremo distal en vena cava superior. No se observan lesiones óseas.

IMPRESIÓN:
Control Ca periampular, sin cambios respecto a TC previa. Ateromatosis aórtica.